Informe de TC de tórax

Hallazgos:
Árbol tráqueo-bronquial principal permeable. Cambios post quirúrgicos de lobectomía superior izquierda. Bandas de aspecto cicatricial en ambas bases pulmonares, sin cambios con respecto a estudio previo. No se observan focos de condensación. Pequeños nódulos pulmonares en el lóbulo inferior derecho el mayor tamaño de 4 mm (imagen 201), sin cambios con respecto a estudio previo. Algunas imágenes sugerentes de impactación mucosa en LID. Persisten las tenues opacidades centrolobulillares descritas en las regiones superiores, sin cambios. Superficie pleural sin alteraciones. Corazón de tamaño normal. Mínima cantidad de líquido pericárdico, sin cambios. Grandes vasos mediastínicos de calibre y trayecto normales. No se observan linfonodos mediastínicos aumentados de tamaño. Clips quirúrgicos en región hiliar izquierda. Persiste aumento difuso del tamaño de la glándula tiroidea, sin cambios. Esqueleto torácico sin lesiones traumáticas ni infiltrativas evidentes.

Impresión diagnóstica:
Nódulos pulmonares derechos estables. Signos de bronquiolitis respiratoria, sin cambios. Resto del estudio sin variación significativa.